Informe de TC de tórax
Descripción de hallazgos: Tráquea y vía aérea principal permeable. Condensaciones atelectásicas de segmentos basales de ambos lóbulos inferiores, con extensión a segmento superior de lóbulo inferior a izquierda asociadas a derrame pleural bilateral de carácter leve. Pequeños focos en “vidrio esmerilado” difusos de mayor representación a izquierda. Enfisema paraseptal Grandes vasos mediastínicos de configuración habitual. Linfonodos mediastínicos de hasta 10 mm de diámetro. Corazón de tamaño normal. No se observa derrame pericárdico. Tubo endotraqueal a 44 mm de la carina. Catéter venoso central ingresando por vena subclavia izquierda con su extremo distal en vena braquiocefálica izquierda. Trombo parcial en vena yugular interna derecha
Impresión: Foco de condensación del segmento superior del lóbulo inferior izquierdo asociado a múltiples pequeños focos en “vidrio esmerilado”, que pudieran estar en contexto infeccioso. Enfisema paraseptal Derrame pleural bilateral de carácter leve. Trombo parcialmente oclusivo en vena yugular interna derecha